Hallazgos:
Se cuenta con tomografía computada previa del 16.06.2009 para comparar. Tráquea y bronquios principales permeables. Los nódulos pulmonares del lobulo superior e inferior derecho, ambos menores de 4 mm, no presentan cambios. Pequeño nódulo densamente calcificado en el segmento basal lateral del lobulo inferior izquierdo, menor de 2 mm. No se observa derrame pleural. Grandes vasos mediastínicos de calibre normal. No identifico adenopatías mediastínicas. Placas ateromatosas calcificadas en arteria coronaria derecha y circunfleja. No observo derrame pericárdico. Cámaras cardiacas de tamaño normal. No se observa derrame pericárdico. Importantes cambios degenerativos de la columna dorsal, con extensa proliferación osteofítica vertebral.

Impresión:
Pequeños nódulos pulmonares de aspecto tomográfico indeterminado, sin variación respecto a examen previo. Pequeño nódulo calcificado de aspecto benigno en lóbulo inferior izquierdo. Ateromatosis calcica aortica y coronaria.